Informe de TC de tórax

Antecedentes:
Neoplasia vesical operada.

Descripción de hallazgos:
Vía aérea permeable. Engrosamiento leve de paredes bronquiales. No se observan focos de condensación o nódulos sospechosos. Bandas atelectásicas subsegmentarias en la língula y lóbulo inferior izquierdo. Pleura normal. Aorta y arteria pulmonar de calibre conservado. Placas de calcio en la pared aórtica y arterias coronarias. Corazón normal. Leve cantidad de líquido pericárdico. Linfonodos hiliares y mediastínicos de tamaño normal. Estructura ósea sin lesiones destructivas o infiltrativas. Nódulo mamario izquierdo de 19 mm, de contorno bien delimitado y homogéneo.

Impresión diagnóstica:
Sin evidencias de diseminación en el tórax. Leve derrame pericárdico. Nódulo mamario izquierdo.